Tomografía computada de tórax

Descripción de hallazgos:
Traquea y bronquios principales permeables. Pulmones bien insuflados. Persiste nódulo pulmonar de aspecto indeterminado en el segmento superior del lóbulo inferior derecho que mide 4 mm. de diámetro. No se observan otros nódulos. No se observa derrame pleural. Corazón de tamaño normal. Grandes vasos de calibre y configuración normal. No se observan linfonodos aumentados de tamaño ni masas mediastínicas.

Impresión:
Control de nódulo en el segmento superior del lóbulo inferior derecho sin cambios respecto a examen previo.